Informe de TC de tórax
Hallazgos: Tráquea y bronquios permeables, de calibre conservado. Parénquima pulmonar de estructura conservada, sin focos de condensación ni signos de enfermedad pulmonar intersticial. No se observan nódulos mayores de 3 mm. Superficies pleurales normales. Grandes vasos de trayecto y calibre conservado. Corazón de tamaño normal. Discreta cantidad de líquido pericárdico. Linfonodos hiliares y mediastínicos normales.
Impresión: Examen sin hallazgos sugerentes de enfermedad pulmonar intersticial.